TOMOGRAFÍA COMPUTADA DE TÓRAX

DESCRIPCIÓN DE HALLAZGOS:
Aorta torácica permeable. No se observa flap de disección ni hematoma intramural. Válvula aórtica bicúspide bicomisural por fusión del velo coronariano izquierdo y no coronariano. Engrosamiento y gruesa calcificación valvular, sin limitación significativa de la apertura valvular. Medidas aórticas: Segmento Medida (mm) Anillo valvular aórtico 29 x 29 Porción sinusal 54 x 54 x 40 Unión sino-tubular 41 x 40 Aorta ascendente proximal 39 x 37 Aorta ascendente distal 36 x 35 Arco aórtico transverso 30 x 35 Arco aórtico distal 27 x 29 Istmo 26 x 27 Aorta descendente 23 x 22 Aorta infradiafragmática 23 x 25 Aorta a la altura del tronco celíaco 24 x 25 Aorta a la altura de la arteria mesentérica superior 21 x 23 Aorta a la altura de las arterias renales 18 x 18 Aorta infrarrenal 16 x 16 Válvula aórtica con placas de calcio de sus velos. Vasos supraaórticos permeables. Como variante anatómica la AC común izquierda se une al tronco braquiocefálico derecho. El tronco de la arteria pulmonar dilatado la región proximal, mide 48 mm. El tercio medio de calibre conservado mide 28 mm. Corazón de tamaño normal. No se observa derrame pericárdico. Ateromatosis cálcica de arterias coronarias. No se observa linfonodos mediastínicos aumentados de tamaño. No se observa derrame pleural ni engrosamientos pleurales. Árbol traqueo-bronquial principal permeable. No se observan focos de condensación. Tenues opacidades en vidrio esmerilado de 5 mm en el segmento apicoposterior del LSI (imagen 63) y en el segmento superior del LII (imagen 81) Esqueleto óseo torácico sin lesiones de aspecto agresivo. Lóbulo tiroideo izquierdo aumentado de tamaño.

IMPRESIÓN:
Válvula aórtica bicúspide con cambios degenerativos. Dilatación de la raíz aórtica con mínima dilatación de la aorta ascendente proximal. Dilatación de la raíz de la arteria pulmonar. Tenues opacidades en vidrio esmerilado en el LSI y LII, de probable origen inflamatorio. Ateromatosis coronaria. Bocio.